Hallazgos:
Árbol traqueo bronquial principal permeable. Engrosamiento de las paredes bronquiales. Enfisema paraseptal leve de predominio en lóbulos superiores. Opacidades reticulares periféricas asociadas a bronquioloectasias por tracción de predominio en lóbulo inferior derecho y lóbulo medio. Nódulo pulmonar subsólido mixto en segmento posterior del lóbulo superior derecho, de 14 mm en su eje mayor (imagen 70). Pericardio sin alteraciones. Corazón de tamaño normal. Ateromatosis cálcica en aorta, troncos supraaórticos y coronarias. Grandes vasos mediastínicos son de calibre y trayecto conservados. No se observan linfonodos mediastinicos aumentados de tamaño. Linfonodo paratraqueal izquierdo calcificado. Hernia hiatal por deslizamiento. Pequeña hernia diafragmática posterior con contenido adiposo. Hemangioma vertebral en T12. Vesícula biliar poco distendida, con calcificaciones parietales y cálculos en su interior. Imágenes nodulares en ambas glándulas suprarrenales, hipodensos, con aspecto de adenomas.

Impresión diagnóstica:
Leve enfisema pulmonar. Enfermedad pulmonar difusa asociado a colagenopatía, con algunos elementos de fibrosis, con patrón posible UIP. Nódulo pulmonar subsólido mixto de 14 mm, se sugiere controlar. Ateromatosis cálcica aorto coronaria. Hernia hiatal por deslizamiento. Colelitiasis y calcificación de las paredes vesiculares que puede corresponder a una vesícula escleroatrófica.